Informe de TC de tórax

Descripción de hallazgos:
La raíz aórtica es de morfología tricúspide, con engrosamiento no calcificado de la comisura anterior izquierda, compatible con fusión de velos. La aorta mide 4,7 cm a nivel sinusal, sin variación significativa al comparar con examen previo, sin embargo en la unión sinotubular mide 35 mm, con un aumento de 2 mm respecto a examen previo, y la aorta ascendente en su tercio medio mide 42 mm, 1 mm mayor que en examen previo. Aorta descendente de calibre normal. No se observan imágenes endoluminales ni engrosamientos parietales de la aorta. Las arterias coronarias tienen origen normotopico y presentan calibre conservado. Corazón de tamaño normal. Arteria pulmonar permeable y de calibre normal. Esteatosis hepática difusa.

Impresión:
Aorta bicúspide funcional por fusión de velos. Dilatación de la aorta ascendente, que ha aumentado discretamente en las porciones sinotubular y tubular al comparar con examen previo. Esteatosis hepática difusa.